HALLAZGOS:
Árbol traqueo bronquial de calibre conservado, permeable. Tronco de la arteria pulmonar se encuentra aumentado de calibre hasta 3.5 cm de diámetro máximo, permeable, su tronco principal y ramas principales. Aorta y vasos supra aórticos de configuración y calibre conservado. Se observan clips quirúrgicos en la región mediastínica, espacio pre vascular y en relación a arterias coronarias como cambios post quirúrgicos. Alambres de esternotomía. No observo linfonodos mediastínicos aumentados de tamaño. Corazón aumentado de tamaño en forma global. Campos pulmonares bien expandidos, se identifica opacidades en vidrio esmerilado en forma bilateral, homogénea y difusa, engrosamiento de septos e interticio peri bronco vascular. No se identifican imágenes nodulares ni que sugieran condensación. No observo signos de neumotórax.

IMPRESIÓN:
Signos de hipertensión pulmonar. Disfunción ventricular derecha. Cardiomegalia. Edema pulmonar. Cambios post quirúrgicos secundarios a revascularización coronaria.